TC de tórax
Hallazgos: Nódulo de 8 mm. en el segmento lingular inferior izquierdo. No se observan focos de condensación. Superficies pleurales normales. Grandes vasos de configuración y calibre conservado. Corazón de tamaño normal. Linfonodos mediastínicos sin alteración.
Impresión: Nódulo pulmonar izquierdo que puede corresponder a un implante secundario.